TC DE TÓRAX

DESCRIPCIÓN DE HALLAZGOS:
Secuela de traqueostomía con deformidad sacular posterolateral derecha sin cambios. Leve cuantía de secreciones en tráquea distal y bronquio fuente izquierdo. Repermeabilización del bronquio para el LII. Escasa reexpansión de la atelectasia del LII. Persiste la atelectasia parcial del LID y la subsegmentaria lingular inferior sin cambios. Regresión prácticamente total del foco de vidrio esmerilado posterior del LSD. No han aparecido focos de condensación, nuevas opacidades en vidrio esmerilado ni nódulos pulmonares. Persiste leve derrame pleural izquierdo con pequeño lóculo lateral, de similar cuantía y características. Ha reaparecido derrame pleural laminar a derecha. Sendos catéteres epicutáneos con extremos distales en vena cava superior. Resto el estudio no ofrece nuevos hallazgos relevantes que consignar.